Informe de TC de tórax

Hallazgos:
Arteria pulmonar de calibre normal, permeable, alcanza adecuada opacificación a nivel del tronco y sus ramas principales. Aorta torácica de calibre normal, permeable, desde al arco al istmo se observan placas de ateroma mixtas de hasta 6 mms. de espesor, que no generan estenosis significativa a este nivel. Leve ateromatosis de los vasos supraaórticos, los cuales se observan permeables y de calibre normal. Corazón de tamaño normal, ateromatosis de arterias coronarias. No observo linfonodos mediastínicos aumentados de tamaño. Pulmones adecuadamente insuflados, no se identifican nódulos ni condensaciones en el espesor del parénquima. No se observa derrame pleural. No se identifica neumotórax.

Impresión:
Ateromatosis de aorta torácica y de vasos supraaórticos que no genera estenosis significativa. Ateromatosis de arterias coronarias.